Informe de TC de tórax
Hallazgos: Árbol tráqueo-bronquial principal permeable. Grandes vasos mediastínicos de trayecto y calibre normal. Corazón de tamaño normal. Relleno alveolar peribronquial en segmentos basales de ambos segmentos inferiores, asociado a vidrio esmerilado. Múltiples nódulos pulmonares sólidos bilaterales, mas abundantes en lóbulos superiores, miden entre 3 y 5 mm. en el LSD hay dos imágenes aéreas de menos de 10 mm que pueden corresponder a quistes o mínimo enfisema. Mínimo derrame pleural izquierdo. No se observa linfonodos mediastínicos aumentados de tamaño. Catéter de doble lumen con extremo en VCI.
Impresión diagnóstica: Pequeñas imágenes aéreas en LSD, en este contexto plantean diagnostico diferencial entre quistes y mínimo enfisema, múltiples nódulos pulmonares, se sugiere controlar. Condensaciones en segmentos basales de ambos lóbulos inferiores, pueden corresponder a atelectasias. Mínimo derrame basal izquierdo.